DESCRIPCIÓN DE HALLAZGOS: Árbol traqueo-bronquial principal permeable. Atelectasia parcial del segmento posterior del LSD y atelectasias subsegmentarias del LID secundarias a moderado neumotórax derecho. No se observan imágenes de condensación ni nódulos mayores a 4 mm. Superficies pleurales y pericardio sin alteraciones. Corazón de tamaño normal. Grandes vasos mediastínicos de trayecto y calibre normales. No se observan linfonodos mediastínicos aumentados de tamaño. Esqueleto torácico sin lesiones traumáticas ni infiltrativas evidentes. Hígado con disminución de su densidad en forma difusa. Nefrolitiasis izquierda no obstructiva de 3 mm.
IMPRESIÓN DIAGNÓSTICA: Neumotórax derecho moderado, asociado a atelectasias subsegmentarias del LSD y LID. Esteatosis hepática difusa. Nefrolitiasis izquierda no obstructiva.